DESCRIPCIÓN DE HALLAZGOS:
Árbol traqueo-bronquial principal permeable. Engrosamiento difuso de las paredes bronquiales. Moderado enfisema pulmonar de predominio centrolobulillar, mayor en lóbulos superiores. Quiste de 10 mm en el segmento apical del lóbulo superior derecho. Pulmones adecuadamente insuflados, sin imágenes de condensación. Nódulo de 6 mm poligonal en relación a la cisura menor, con aspecto de linfonodo intrapulmonar. Superficies pleurales y pericardio sin alteraciones. Corazón de tamaño normal. Calcificaciones en arterias coronarias. Grandes vasos mediastínicos de trayecto y calibre normales. No se observa linfonodos mediastínicos aumentados de tamaño. Esqueleto torácico sin lesiones traumáticas ni infiltrativas evidentes. Imagen hipodensa renal izquierda de aspecto quístico de 15 mm.

IMPRESIÓN:
Moderado enfisema pulmonar.